INFORME DE TC DE TÓRAX

DESCRIPCIÓN DE HALLAZGOS:
Vía aérea central permeable. Atelectásicas en banda en lóbulo superior derecho y segmentarias en língula y lóbulos inferiores. No identifico focos de condensación ni nódulos pulmonares. Derrame pleural bilateral de leve cuantía a derecha y laminar a izquierda. Corazón de tamaño normal, sin derrame pericárdico. Grandes vasos mediastínicos de trayecto y calibre normales. No se identifican adenopatías mediastínicas. Sonda de alimentación con extremo distal en unión gastroesofágica No se observan de lesiones óseas de aspecto agresivo. Secuelas de fracturas costales bilaterales. Leve hidroneumoperitoneo, en contexto postquirúrgico.

IMPRESIÓN DIAGNÓSTICA:
Sin evidencias de diseminación al tórax. Atelectasias bilaterales. Derrame pleural de leve cuantía a derecha y laminar a izquierda. Sonda de alimentación en posición alta.